Descripción de hallazgos:
Examen técnicamente adecuado, con buena opacificación de la arteria pulmonar y sus ramas. Se observan defectos de llene endovasculares en el árbol arterial pulmonar compatibles con trombos, que comprometen los segmentos basal posterior y basal lateral del LID, y segmento medial del lóbulo medio. Tronco de la arteria pulmonar de 25 mm de diámetro. Relación VD/VI < 1. Ambos valores en rango normal. Aumento de calibre de la vena ázigos, delimitando como variante anatómica un lóbulo accesorio de la ázigos. Importante compromiso ateromatoso de la aorta, con múltiples placas de ateroma calcificadas. Calcificaciones parietales de arterias coronarias. Linfonodos en relación al cayado de la aorta que miden hasta 14 mm. de diámetro mayor. Corazón de tamaño aumentado. Derrame pleural laminar a izquierda. Árbol traqueo-bronquial principal permeable. Pulmones adecuadamente insuflados, signos de congestión leve. Hernia hiatal. Esqueleto torácico con cambios degenerativos. Se identifican 4 lesiones focales hepáticas hipodensas., la de mayor tamaño, en el segmento VI-VII, mide 2,3 cm, puede corresponder a un implante secundario.

Impresión:
Signos de tromboembolismo pulmonar multisegmentario, sin signos de sobrecarga ventricular ni hipertensión pulmonar. Adenopatias paraórticas. Derrame pleural laminar a izquierda. Lesiones hepáticas hipodensas., la de mayor tamaño, en el segmento VI-VII, que podría corresponder a un implante secundario. Hernia hiatal. Signos de congestión pulmonar leve.